TC de tórax
Hallazgos: Se logra adecuado contraste a nivel de arteria pulmonar y ramas segmentarias. No se observan defectos de llene sugerentes de trombos. Arteria pulmonar a nivel de la bifurcación de calibre normal. Resto de gandes vasos mediastínicos de trayecto y calibre normal. Cámaras cardiacas de tamaño normal, sin desviación de septo y con relación VD/VI menor a 1. Árbol tráqueo-bronquial principal permeable. Algunos signos de hipoinsuflación. No se observan imágenes de condensación ni nódulos. Escaso enfisema centrolobulillar. No se observa derrame pleural. Linfonodos mediastínicos de tamaño normal.
Impresión: Examen sin evidencia de tromboembolismo pulmonar. Escaso enfisema pulmonar.